Descripción de hallazgos: El árbol bronquial principal se observa permeable. Ateromatosis calcica aortica. Corazón de tamaño normal. Nódulos subpleurales de hasta 5 mm en relación a lóbulo superior e inferior derecho. Nódulo sólido, de 4 mm de diámetro en el segmento basal anterior del lóbulo inferior derecho. Nódulo solido de 4 mm en segmento superior del lóbulo inferior izquierdo. No se observa derrame pericardico ni derrame pleural. No se identifican linfonodos mediastinicos aumentados de tamaño.
Impresión: Nódulos pulmonares bilaterales, de naturaleza indeterminada. Nódulos subpleurales de naturaleza indeterminada, muy probablemente benignos.